Informe de TC de tórax

Descripción de hallazgos:
Se obtiene adecuada opacificación de la arteria pulmonar, la que es de calibre normal a nivel de su tronco principal. No se observa imágenes endoluminales sugerentes de trombos. El árbol tráqueo bronquial principal se observa permeable. En ambos pulmones se observa engrosamiento septal nodular con aspecto de linfangitis carcinomatosa. Derrame pleural bilateral de moderada a severa cuantía. Linfonodos mediastínicos de tamaño dentro de límites normales. Estructuras vasculares mediastínicas de configuración habitual. Corazón de tamaño normal con leve a moderado derrame pericárdico. Las lesiones focales escleróticas en los cuerpos vertebrales.

Impresión:
Examen negativo para tromboembolismo pulmonar. Imágenes compatibles con linfangitis carcinomatosa. Derrame pleural bilateral de moderada a severa cuantia. Moderado derrame pericárdico.